Hallazgos:
Examen con adecuada opacificación de la arteria pulmonar y sus ramas, sin identificarse defectos de llene categóricos compatibles con trombos. Tronco de la arteria pulmonar de 26 mm de diámetro. Corazón levemente aumentado de tamaño, con relación VD/VI < 1. Ateromatosis coronaria. Grandes vasos mediastínicos permeables, de calibre normal. Ateromatosis aórtica y de vasos supraaórticos. No se observan linfonodos aumentados de tamaño. Linfonodos paratraqueal e hiliares derechos calcificados. No se identifica derrame pleural ni pericárdico. Vía aérea principal permeable. Bandas atelectásicas basales bilaterales. No se identifican focos de condensación. No se observan lesiones óseas traumáticas ni de aspecto agresivo. Lesión esclerótica de 14 mm en el aspecto posterior de la 10° costilla izquierda compatible con foco de enostosis. Quiste hepático simple en el segmento V, mide 22 mm. Quiste simple renal derecho de 28 mm en la unión de los tercios superior y medio.

Impresión:
Sin evidencia de tromboembolismo pulmonar. Cardiomegalia leve. Ateromatosis aortocoronaria y de vasos supraaórticos. Quistes simples hepático y renal derecho.